Tomografía computada de tórax

Antecedentes:
Sospecha de tumor pulmonar, hemoptisis reciente. Se cuenta con Angiotc reciente del 26 de enero de 2019.

Hallazgos:
Artefacto por movimiento respiratorio. Vía aérea principal permeable, con abundantes secreciones en el lumen de la tráquea. Engrosamiento difuso las paredes bronquiales. Enfisema pulmonar paraseptal sustancial y centrolobulillar leve. Micronódulos centrolobulillares mal definidos en vidrio esmerilado de predominio periférico en los lóbulos superiores. Persiste sin cambios foco de condensación periférico en el segmento medial del lóbulo medio, con áreas centrales hipodensas y al menos dos imágenes redondeadas vasculares periféricas de hasta 5 mm en relación a arteriolas pulmonares, que no han variado. Esta condensación se extiende al tejido adiposo extrapleural. Nódulos centrolobulillares múltiples en vidrio esmerilado en el lóbulo medio. Bandas atelectásicas bibasales y tenue vidrio esmerilado periférico en los lóbulos inferiores. No se observa derrame pleural ni neumotórax. Grandes vasos mediastínicos permeables y de calibre normal. Corazón de tamaño normal, no se observa derrame pericárdico. Adenopatías mediastínicas paratraqueales superiores derechas, subcarinales, subaórticas, prevasculares derechas e hiliares derechas, de hasta 15 mm en la región subcarinal. Pequeña hernia hiatal por deslizamiento. No se observa lesiones óseas de aspecto agresivo.

Impresión diagnóstica:
Condensación en el lóbulo medio, con elementos sugerentes de necrosis, que puede ser de origen inflamatorio o neoplásico y pequeños seudoaneurismas de arteriolas pulmonares. Adenopatías hiliares derechas y mediastínicas bilaterales. Enfisema pulmonar y signos de bronquiolitis respiratoria asociada a hábito tabáquico. Nódulos centrolobulillares en el lóbulo medio, que pueden ser de origen inflamatorio o hemorrágico. Pequeña hernia hiatal por deslizamiento.